TC de tórax

Descripción de hallazgos:
Examen técnicamente adecuado, con buena opacificación de la arteria pulmonar y sus ramas hasta nivel segmentario.No se observan defectos de llene compatibles con trombos. Tronco de la arteria pulmonar de 21 mm de diámetro. Cámaras cardiacas de tamaño conservado, con relación VD/VI < 1. Grandes vasos mediastínicos sin alteraciones. No se observan linfonodos mediastínicos aumentados de tamaño. Superficies pleurales y pericardio sin alteraciones. Árbol traqueo-bronquial principal permeable. Pulmones adecuadamente insuflados, sin imágenes de condensación ni nódulos. Severa escoliosis dorso-lumbar, con convexidad izquierda, con material de osteosíntesis y severa anquilosis de los elementos posteriores a nivel dorsal bajo.

Impresión:
Examen sin hallazgos sugerentes de tromboembolismo pulmonar. Severa escoliosis dorso-lumbar, con convexidad izquierda, con material de osteosíntesis y severa anquilosis de los elementos posteriores a nivel dorsal bajo.